TC DE TÓRAX
HALLAZGOS: Árbol traqueobronquial principal permeable. Múltiples focos de vidrio parcheados bilaterales, leve morfología redondeada y distribución periférica, con algunas áreas de engrosamiento septal liso con apariencia de empedrado, que comprometen todos los lóbulos pulmonares, de predominio en lóbulos inferiores. Superficies pleurales y pericardio sin alteraciones. Corazón de tamaño normal. Grandes vasos mediastínicos de trayecto calibre normal. Ateromatosis aórtica No se identifican linfonodos mayores 10 mm. No se identifican lesiones óseas de aspecto agresivo. Nódulo tiroideo derecho de 9 mm. En las porciones visibles de abdomen se identifica una lesión hipodensa de aspecto quística renal izquierda de 18 mm y divertículos de colon sin signos de complicación.
IMPRESIÓN DIAGNÓSTICA: Neumonía multifocal con patrón sugerente de COVID-19. Ateromatosis aórtica. Nódulo tiroideo. Lesión de aspecto quística renal izquierda. Diverticulosis de colon.